HALLAZGOS:
Arbol tráqueo bronquial principal permeable. En el parénquima pulmonar no se encontró áreas sugerentes de contusión. Opacidades subpleurales bibasales, de aspecto hipoventilatorio. No se observa fracturas. No se observa derrame pleural. No se observa neumotórax. Aorta y arteria pulmonar de calibre normal, calcificaciones aórticas. Corazón de tamaño normal. No hay alteraciones pericárdicas.